TC DE TÓRAX

HALLAZGOS:
Tráquea y bronquios principales permeables y de calibre normal. No se observan bronquiectasias. No se visualizan focos de condensación, nódulos ni signos de enfermedad intersticial. Superficies pleurales normales. Grandes vasos de configuración y calibre conservado. Ateromatosis aórtica. Corazón de tamaño normal. Linfonodos hiliares y mediastínicos de tamaño y estructura conservada. Glándulas suprarrenales normales. Cálculo renal izquierdo de 5 mm de diámetro.

IMPRESIÓN DIAGNÓSTICA:
Ateromatosis aórtica. Litiasis renal izquierda. No se observan otros hallazgos.